Informe de TC de tórax
Hallazgos: No se observa lesiones pulmonares medibles. Pequeño nódulo del lóbulo superior derecho subcentimétrico, sin variaciones. No han aparecido nuevos nódulos pulmonares. Placas pleurales calcificadas bilaterales sin cambios. Banda atelectásica basal izquierda. No se observan linfonodos mediastínicos aumentados de tamaño. Grandes vasos mediastínicos sin alteraciones. Cámaras cardiacas de tamaño normal. No se observa derrame pleural. No se observa derrame pleural. Esqueleto visible sin alteraciones.